Descripción de hallazgos: Árbol tráqueo-bronquial principal permeable. Grandes vasos mediastínicos de trayecto y calibre normal. Foco de condensación que compromete los segmentos basales del lóbulo inferior derecho. Atelectasias subsegmentarias basales izquierdas. Numerosos nódulos pulmonares sólidos bilaterales de distribución al azar de hasta 11 mm. No se observa derrame pleural. No se observa linfonodos mediastínicos aumentados de tamaño. Corazón de tamaño conservado. Leve derrame pericárdico.
Impresión: Foco de condensación basal derecho. Nódulos pulmonares bilaterales compatibles con implantes secundarios. Leve derrame pericárdico.